Informe de TC de tórax
Hallazgos: Examen parcialmente completado, por paro cardiorrespiratorio presencial de la paciente, durante realización del examen, en estas condiciones: La distribución del contraste es errática en el árbol vascular. Se opacifica cava superior parcialmente, parte de la inferio por reflujo y arteria pulmonar (permeable en ramas segmentarias). Aorta ascendente proximal, mide hasta 50 mm. Aorta descendente, mide 40 mm. Cámaras cardiacas de tamaño conservado, con relación VD/VI < 1. Tronco de arteria pulmonar no evaluable. Superficies pleurales sin alteraciones. Severo derrame pericardico Fenomenos hipoventilatorios en parénquima pulmonar.